TC DE TÓRAX

DESCRIPCIÓN DE HALLAZGOS:
Vía aérea principal permeable. No se observa focos de condensación ni nódulos pulmonares de aspecto sospechoso. Banda atelectásica en el segmento medial del lóbulo medio. Nódulo completamente calcificado de 17 mm en el segmento basal posterior del lóbulo inferior derecho, benigno. No se observa derrame pleural. Grandes vasos mediastínicos de calibre normal. Calcificaciones parietales aórticas. Corazón de tamaño normal, no se observa derrame pericárdico. Extensas calcificaciones en arterias coronarias. No se identificaron adenopatías. Algunos linfonodos mediastínicos e hiliares derechos calcificados. No se observa lesiones óseas de carácter agresivo.

IMPRESIÓN:
Ateromatosis aortocoronaria.